Hallazgos:
Examen técnicamente adecuado, con buena opacificación de la arteria pulmonar y sus ramas. Dudoso defecto de llene lineal de la arteria segmentaria para la língula en el lóbulo superior izquierdo. No se observan otros defectos de llene sugerentes de trombos. Tronco de la arteria pulmonar de 30 mm de diámetro. Cámaras cardiacas de tamaño conservado, con relación VD/VI < 1. Grandes vasos mediastínicos sin alteraciones. Leve dilatación de arterias bronquiales de hasta 4 mm. Adenopatía hiliar izquierda de hasta 13 mm en su eje menor. Superficies pleurales y pericardio sin alteraciones. No se observa derrame pleural ni neumotórax. Árbol traqueo-bronquial principal permeable. Múltiples focos de condensación y focos en vidrio esmerilado parcheados, de predominio periférico y algunos con morfología redondeada, que comprometen todos los lóbulos pulmonares. Se asocia a engrosamiento septal con morfología en empedrado. Esqueleto torácico sin lesiones destructivas evidentes. En los segmentos visibles del abdomen destaca hígado de contornos nodulares e hipertrofia del lóbulo caudado y colecistolitiasis.

Impresión:
Dudoso defecto lineal de llene de la arteria segmentaria del lóbulo superior izquierdo, que puede corresponder a un pequeño trombo. Neumonía multifocal con patrón típico para COVID-19. Adenopatía hiliar izquierda. Leve dilatación del tronco de la arteria pulmonar, inespecífico. Cirrosis hepática. Colecistolitiasis.